INFORME DE TC DE TÓRAX

HALLAZGOS:
Árbol traqueobronquial principal permeable. Pulmones sin focos de condensación. Pequeñas dilataciones bronquiectásicas asociada a atrapamiento aéreo lobulillar en lóbulos inferiores. Se observa un nódulo sólido de 11mm, en la región basal lateral del lóbulo inferior izquierdo, adyacente a la pleura (imagen 231). Otro pequeño nódulo sólido de 3mm en el segmento basal lateral del LID (imagen 169). Superficies pleurales sin alteraciones. No se observan linfonodos aumentados de tamaño. Grandes vasos mediastínicos de trayecto y calibre normal. Ateromatosis aórtica y coronaria. Silueta cardíaca de tamaño normal. Cambios degenerativos multisegmentarios en la columna dorsal.

IMPRESIÓN:
Nódulos pulmonares de naturaleza indeterminada.